Informe de TC de tórax

Antecedentes:
Tumor vesical avanzado. Falla renal. EPOC grave descompensado. Búsqueda de foco infeccioso probable.

Hallazgos:
Engrosamiento de paredes bronquiales, mayor en el lóbulo superior derecho. En el segmento posterior del lóbulo superior derecho se observa una cavidad residual que mide es 5,2 x 3,7 x 3,9 cm, de pared fina ( 3 mm), en cuyo interior se observa una formación nodular, de contornos bien delimitado, que se ubica hacia posterior gravitatorio dependiente. Se asocia a imagen de partes blandas a modo de engrosamiento pleural que ocupa en parte también el tejido adiposo extra pleural, sin evidencia de destrucción ósea o invasión del canal raquídeo. Enfisema pulmonar de predominio centrolobulillar moderado. Pequeña opacidad focal periférica en el segmento posterior del lóbulo inferior derecho de aspecto inflamatorio. Aorta de trayecto y calibre conservado con placas de ateroma parietales. Calcificaciones en arterias coronarias. Aumento de calibre del tronco de la arteria pulmonar ( 41 mm) y de arterias segmentarias en relación a su bronquio acompañante. Corazón de tamaño dentro límites normales. Linfonodos hiliares y mediastínicos de tamaño normal. Esófago de grosor conservado. Hernia diafragmática posterior izquierda con contenido adiposo. Estructura ósea sin lesiones destructivas o infiltrativas.

Impresión diagnóstica:
Lesión cavitada de aspecto cicatricial-residual en el lóbulo superior derecho, ocupada por una formación nodular que impresiona corresponder a un aspergiloma. Enfisema pulmonar. Aterosclerosis aórtica y coronaria. Signos de hipertensión pulmonar.